Informe de TC de tórax

Descripción de hallazgos:
Vía aérea principal permeable. No se observa focos de condensación. Nódulo pulmonar de 4 mm en el segmento basal lateral del lóbulo inferior izquierdo (174). Grandes vasos mediastínicos de calibre conservado. Calcificaciones parietales aórticas. Corazón de tamaño normal. Calcificaciones en arterias coronarias. No se observa derrame pericárdico, tampoco derrame pleural. No se observaron adenopatías. Sin lesiones óseas de carácter destructivo.

Impresión:
Pequeño nódulo pulmonar izquierdo de naturaleza indeterminada. Ateromatosis aortocoronaria.